Tomografía computada de tórax

Hallazgos:
Vía aérea central principal permeable. Tubo traqueal a 31mm de la carina. Disminución de volumen del campo pulmonar derecho, con leve desviación del mediastino ipsilateral. Extensos focos de condensación, imágenes de relleno alveolar, lesiones cavitadas en parénquima pulmonar y nódulos pulmonares multifocales, la mayoría con cavitación central y otros de configuración de tipo árbol en brote. Existe compromiso predominante del campo pulmonar derecho. Los focos de condensación de mayor tamaño se ubican en el lóbulo inferior derecho y en lóbulo medio. Las lesiones cavitadas de mayor tamaño se localizan en el segmento posterior del lóbulo superior derecho (40mm), en lóbulo medio (26 y 33mm) y otras en segmentos apical y medial del lóbulo inferior derecho. Las lesiones cavitadas del lóbulo medio y una del segmento medial del lóbulo inferior derecho presentan nivel líquido aéreo, lo que sugiere sobre infección. En particular las lesiones cavitadas del segmento posterior del lóbulo superior derecho y del segmento superior del lóbulo inferior derecho parecen estar comunicadas a la vía aérea. Se asocian bronquiectasias cilíndricas y quísticas de similar ubicación y engrosamiento de los septos. Leve a moderado derrame pleural derecho y laminar izquierdo. A derecha se asocia realce y engrosamiento liso de las hojas pleurales. Pericardio sin derrame significativos. Aorta torácica de calibre normal, con placas ateromatosas calcificadas. Dilatación del tronco de la arteria pulmonar, que mide 33 mm. Vía venosa yugular derecha, con extremo distal en vena cava superior. Corazón de tamaño conservado. Calcificaciones coronarias. Adenopatías mediastínicas paratraqueales derechas, hiliares bilaterales mayores a derecha y subcarinales, de hasta 17 mm. Esqueleto torácico sin lesiones agresivas evidentes. Nódulos tiroideos bilaterales, con uno mayor a derecha de 11 mm. En segmentos visibles del abdomen se identifican calcificaciones de la pared vesicular y una pequeña imagen calcificada que puede corresponder a un cálculo o también ser de origen parietal.

Impresión diagnóstica:
Focos de condensación, relleno alveolar y múltiples nódulos pulmonares cavitados y otros tipo árbol en brote de aspecto infeccioso. Este compromiso es más característico de infección bacteriana por germen atípico (considerar TBC), siendo poco probable etiología viral. Lesiones cavitadas del campo pulmonar derecho posiblemente secuelares, con signos de sobreinfecciòn (nivel hidroaéreo) y algunas aparentemente comunicadas a la vía aérea. Leve a moderado derrame pleural derecho y laminar izquierdo. Bronquiectasias de predominio derecho. Adenopatìas mediastínicas de aspecto reactivo. Ateromatosis aórtica y de vasos coronarios. Nódulos tiroideos.